Tomografía computada de tórax

Descripción de hallazgos:
Árbol tráqueo-bronquial principal permeable. Grandes vasos mediastínicos de trayecto y calibre normal. Placas calcificadas en las paredes de la aorta. Pulmones bien insuflados. En segmento apical del LSD se observa nódulo calcificado de 1.2 cm asociado a bandas lineales de retracción y otros nódulos calcificados < 4mm. LOBULO SEGMENTO DIAMETRO (mm) TIPO LMD Medio 3 Solido LMD lateral 3 Solido LSI anterior 3 Solido No se observa derrame pleural. Linfonodo paratraqueal inferior derecho calcificado, de aprox. 8mm. Resto linfonodos mediastínicos sin alteraciones. Corazón de tamaño normal. Calcificaciones en territorio de arterias coronarias.

Impresión:
Nódulo calcificado en segmento apical del LSD asociado a adenopatía calcificada y bandas cicatriciales, posiblemente en el contexto de secuelas primoinfeccion TBC. Pequeños nodulos pulmonares, de naturaleza indeterminada.